HALLAZGOS:
Árbol tráqueo-bronquial principal permeable. Grandes vasos mediastínicos de trayecto y calibre normal. Engrosamiento septal asociado a múltiples nódulos de distribución bilateral al azar el mayor de 12.5 mm. Pequeño foco de condensación en la língula. No se observa derrame pleural. Engrosamiento irregular nodular de pleura visceral y parietal en región anterior basal derecha. Adenopatías paracardíacas anteriores, axilares derechas y en ventana aortopulmonar. Corazón de tamaño normal. Lesiones líticas en cuerpos vertebrales y arcos costales anteriores. Mastectomia derecha. En la porción visible del hígado se observan lesiones nodulares hipercaptantes de hasta 10 mm.

IMPRESIÓN:
Los hallazgos descritos son compatibles con enfermedad metastásica.